Tomografía computada de tórax

Descripción de hallazgos:
Vía aérea principal permeable, con leve engrosamiento difuso de las paredes. Enfisema pulmonar paraseptal sustancial y centroacinar leve. No se observa focos de condensación ni nódulos pulmonares de carácter sospechoso. No se observa derrame pleural. Engrosamientos pleuropulmonares apicales bilaterales. Glándula tiroides con algunos nódulos hipodensos bilaterales. Grandes vasos mediastínicos permeables y de calibre conservado, con placas de ateroma calcificadas parietales aórticas. Corazón de tamaño normal, no se observa derrame pericárdico. No se observa adenopatías mediastínicas ni hiliares. Linfonodo cervical inferior izquierdo de 14 mm, que previamente medía 10 mm. Lesiones escleróticas esternales, costales, vertebrales, claviculares y escapulares similares a estudio previo, sin fracturas.

Impresión diagnóstica:
Compromiso osteoblástico difuso de aspecto secundario, estable. Leve aumento de tamaño de una adenopatía cervical inferior izquierda. Enfisema pulmonar. Ateromatosis aórtica. Pequeños nódulos tiroideos bilaterales.